Tomografía computada de tórax
Hallazgos: Examen técnicamente adecuado, con buena opacificación de la arteria pulmonar y sus ramas. No se identifican defectos de llene en el árbol arterial pulmonar que sean compatibles con trombos. Tronco de la arteria pulmonar mide 18 mm. Cámaras cardíacas de tamaño conservado, con relación VD/VI <1. No se observa derrame pericárdico. Grandes vasos mediastínicos de trayecto y calibre habituales. Adenopatía hiliar derecha de 10 mm. Focos de condensación multifocales bilaterales de similar distribución, con menor ocupación del espacio aéreo en el aspecto posterior de ambos lóbulos inferiores. Opacidades en vidrio esmerilado multifocales bilaterales son de similar distribución y densidad. Lesión quística aérea de 7 mm anteromedial del lóbulo inferior izquierdo, sin cambios. No se ha agregado derrame pleural. Estructura ósea sin lesiones de aspecto agresivo.
Impresión: Sin evidencia de tromboembolismo pulmonar. Neumonía multifocal de discreta menor extensión.